Tomografía computada de tórax
Hallazgos: Árbol traqueobronquial principal permeable. Pulmones adecuadamente insuflados. No se observa foco de condensación ni nódulos pulmonares sospechosos. Grandes vasos mediastínicos de trayecto y calibre conservados. El tronco de la arteria pulmonar mide 20mm. Superficie pleural y pericardio sin alteraciones. Corazón de tamaño normal. Linfonodo en tejido adiposo epipericárdico de 6 mm, inespecífico. No se observa linfonodos mediastínicos ni hiliares aumentados de tamaño. Esqueleto óseo torácico sin lesiones de aspecto traumático ni infiltrativo evidentes.
Impresión diagnóstica: Examen sin hallazgos patológicos.